Informe de TC de tórax

Hallazgos:
Aorta torácica permeable, con extensas placas de ateroma parcialmente calcificadas parietales, de superficie irregular. Las medidas de la aorta son (en mm): Plano valvular: 23 Región sinusal: 39 Unión sinotubular: 31 Aorta ascendente: 42 Istmo : 30 Aorta descendente proximal: 51 Aorta descendente media (venas pulmonares ): 53 mm Aorta descendente distal (diafragma): 64 Trombo periférico en aorta descendente distal. El origen de los troncos supraaórticos es normal, con algunas placas de ateroma parcialmente calcificadas en el origen de la arteria subclavia que determinan estenosis no significativa en el diámetro del lumen. No se observa extravasación del medio de contraste ni alteraciones del tejido circundante al aneurisma. El tronco de la arteria pulmonar es de calibre normal, mide 27 mm. Cámaras cardiacas de tamaño conservado. Extensas calcificaciones en arterias coronarias. Leve derrame pericárdico. Linfonodos mediastínicos de tamaño normal. Vía aérea principal permeable. No se observan imágenes de condensación. Fenómenos atelectásicos en el lóbulo inferior izquierdo. Leve derrame pleural izquierdo. No se observa neumotórax.

Impresión:
Aneurisma de aorta descendente torácica parcialmente trombosado, sin variaciones significativas de tamaño respecto a examen previo. Dilatación de la aorta ascendente. Ateromatosis cálcica aórtica, de tronco supraaórticos y de arterias coronarias, con placas de aspecto vulnerable aórticas. Leve derrame pleural izquierdo.